TC de tórax

Hallazgos:
Al comparar con estudio previo han disminuido los focos de condensación y algunas áreas de aumento de densidad en vidrio esmerilado, visualizados en estudio previo del 21 de septiembre. No se han agregado otros focos de condensación, imágenes de cavitación ni derrame pleural. Grandes vasos de configuración y calibre normal. Ateromatosis aórtica. Tubo traqueal bien situado. Vía venosa con extremo en vena cava. Corazón de tamaño normal. Linfonodos hiliares y mediastinicos sin variación.